Informe de TC de tórax

Hallazgos:
Tráquea y bronquios principales permeables. No se identifican focos de condensación. Nódulo sólido de 6 mm localizado en segmento lateral del lóbulo medio (imagen 194) Nódulo sólido pericisural en relación de la cisura menor de 3 mm (imagen 133). Otro nódulo sólido pericisural de 5 mm en relación a la cisura mayor izquierda (imagen 191). Pequeña área de vidrio esmerilado asociado a leve dilatación bronquial, en el segmento lateral del lóbulo medio, en relación a la cisura mayor. No se observa derrame pleural ni pericárdico. Corazón de tamaño conservado. Grandes vasos mediastínicos permeables y de calibre conservado. Ateromatosis aórtica calcificada. No se observan linfonodos mediastínicos, hiliares ni axilares aumentadas de tamaño. Adenopatías paracardíacas de hasta 16 mm en el eje mayor. Estructura ósea sin lesiones traumáticas ni infiltrativas.

Impresión diagnóstica:
Pequeños nódulos pulmonares bilaterales, inespecíficos. Opacidad focal en vidrio esmerilado en el LM inespecífica. Adenopatías paracardíacas. Ateromatosis aórtica.